HALLAZGOS: Árbol traqueo-bronquial principal permeable. Pequeño traqueocele posterolateral derecho, sin cambios. No se observa imágenes de condensación ni nódulos pulmonares Atelectasias subsegmentarias en los lóbulos medio e inferior derecho. Mínimo enfisema centrilobulillar. Discreto engrosamiento septal liso pulmonar bilateral, posiblemente por edema intersticial. Leve derrame pleural derecho, de menor cuantía que en el estudio previo. Corazón con dilatación de las cámaras derechas. Calcificaciones de vasos coronarios. Dilatación del tronco de la arteria pulmonar, mide 37 mm. Dilatación de la aorta ascendente, la que mide 44 mm de diámetro, sin cambios significativos. Ateromas aórticos parcialmente calcificados. No se observaron adenopatías. Reservorio de quimioterapia con el extremo distal del catéter en la vena cava superior. Esqueleto torácico sin lesiones de aspecto agresivo.
IMPRESIÓN: Derrame pleural derecho leve, de menor cuantía. Leve enfisema pulmonar. Signos de hipertensión pulmonar. Dilatación de la aorta ascendente. Ateromatosis aortocoronaria.